Tomografía computada de tórax
Hallazgos: Neutropenia febril, neumonía lobar, se compara con tomografía del 3 de febrero de 2020. Hallazgos. Tubo traqueal con extremo distal a 20 mm de la carina. Secreciones traqueales y en el bronquio fuente derecho, con oclusión del bronquio para el lóbulo inferior. Ha aumentado significativamente de extensión el relleno alveolar del pulmón derecho, actualmente compromete gran parte del lóbulo superior y prácticamente la totalidad del lóbulo inferior. También han aparecido algunas opacidades en vidrio esmerilado y nodulares centrolobulillares pequeñas y otras grandes en el lóbulo medio. Foco de relleno alveolar nodular en el segmento anterior del lóbulo superior derecho. Atelectasia parcial del lóbulo inferior izquierdo y completa del lóbulo inferior derecho. Densidades nodulares centrolobulillares en todo el lóbulo superior izquierdo. Derrame pleural bilateral leve, mayor a derecha. No se observa neumotórax. Aumento difuso de tamaño de la glándula tiroides. Grandes vasos mediastínicos permeables. Catéter central periférico izquierdo con extremo distal en vena cava superior. Corazón de tamaño normal. No se observa derrame pericárdico ni adenopatías. Sonda enteral avanzada a estómago. Leve dilatación de arterias bronquiales derechas. Signos de edema del tejido adiposo subcutáneo de la pared torácica. Sin lesiones óseas de carácter agresivo.
Impresión diagnóstica: Significativo aumento del compromiso alveolar bilateral, muy sugerente de infección fúngica. Derrame pleural bilateral. Atelectasia de lóbulos inferiores, con obstrucción bronquial en el lóbulo inferior derecho.